Tomografía computada de tórax

Hallazgos:
Se logra adecuado contraste a nivel de arteria pulmonar y sus ramas segmentarias.No se identifican defectos de llene endoluminales compatibles con trombos. Arteria pulmonar de calibre aumentado, mide 35 mm de diámetro máximo. Corazón aumentado de tamaño, sin derrame pericardico. La relación ventrículo derecho - ventrículo izquierdo es menor a 1 y no se observa desviación del tabique interventricular hacia la izquierda. Aorta toráxica, troncos arteriales supra aorticos y arteria pulmonar permeables, con multiples placas de ateroma calcico parietal. Pulmones bien insuflados. Discreto enfisema centroacinoso. Se identifica masa pulmionar derecha, medial, comprometiendo region subhiliar, localizada principalmente en el segmento superior del LID y en la porcion hiliar del LM, mide 9 x 4 cm, compromete el hilio derecho, cruza la linea media, contacta carina, bronquios fuente derecho e izquierdo y esófago en su tercio medio. Hay compromiso de toda la circunferencia del bronquio intermedio, con colapso segmentario del bronquio para el lóbulo inferior derecho. Compromete vasos interlobares a derecha, sin oclusión. Múltiples linfoadenopatías hiliares a derecha y mediastínicas, de hasta 2 cm. Condensación basal derecha asociado a derrame pleural bilateral de predominio derecho. Nódulo suprarrenal bilateral, el derecho de 2,5cm y el izquierdo de 1cm.

Impresión diagnóstica:
Examen negativo para tromboembolismo pulmonar. Signos de hipertensión pulmonar. Masa pulmonar derecha, con compromiso hiliar ipsilateral y mediastinico, asociado a condensación basal derecha y derrame pleural bilateral mayor a derecha, sugerente de Ca broncogénico. Nódulos suprarrenales.